Descripción de hallazgos: Válvula aórtica bicúspide, con velos severamente calcificados. Aorta torácica de trayecto conservado en todos sus segmentos. Presenta dilatación aneurismática en su porción ascendente. Medidas de la aorta: Segmento Medida (mm) Anillo valvular aórtico 27 x 21 Porción sinusal 38 x 29 Unión sino-tubular 32 Aorta ascendente proximal 45 (15,6 cm2) Aorta ascendente distal 33 Arco aórtico transverso 26 Arco aórtico distal 26 Istmo 29 Aorta descendente 32 Aorta infradiafragmática 23 No se observan calcificaciones ni placas ateromatosas en la raíz ni en la aorta ascendente. Hay mínima calcificación del arco aórtico. Aorta descendente con pequeñas irregularidades parietales sin placa significativas ni ulceradas. Tronco de la arteria pulmonar de calibre conservado mide 25 mm de diámetro. Hipertrofia concéntrica del ventrículo izquierdo. El septo ventricular mide 18 mm. Moderado aumento de tamaño de la aurícula izquierda. Mide 30,5 cm2 su área. Linfonodos mediastínicos de tamaño normal. No se observan adenopatías. Superficies pleurales y pericardio sin alteraciones. Árbol traqueo-bronquial principal permeable. Pulmones adecuadamente insuflados, sin imágenes de condensación ni nódulos sospechosos. Esqueleto torácico sin lesiones.
Impresión: Aneurisma de la aorta ascendente, diámetro máximo 45 mm. Válvula aórtica bicúspide con esclerosis calcificada avanzada. Hipertrofia concéntrica del ventrículo izquierdo. Moderado aumento de tamaño de la aurícula izquierda.